Informe de TC de tórax

Hallazgos:
Vía aérea central permeable. Parénquima pulmonar adecuadamente insuflados, presenta trazas de enfisema, no observo masas o nódulos pulmonares sospechosos. Corazón y vasos mediastínicos de calibre y trayecto normales. No se observan adenopatías hiliares ni mediastínicas. Pleura, pericardio sin alteraciones. En el esqueleto torácico no se observan lesiones destructivas. El imagen de abdomen superior se observa un tumor renal derecho.

Impresión:
No se demostró diseminación torácica.